Hallazgos: Árbol tráqueo-bronquial principal permeable. Grandes vasos mediastínicos de trayecto y calibre normal. Adenopatia subcarinal de 48 x 35mm, de contornos definidos y pared que realza con medio de contraste. Adenopatías paracardíacas derechas de 9 x 8 mm y 16 x 8 mm. Adenopatías paraesofágicas inferiores, la de mayor tamaño de 18 x 13 mm. Adenopatías pericava inferior de 20 x 16 mm.. Pulmones bien insuflados, sin sombras de condensación ni nódulos. Quiste aislado paracisural en segmento anteromedial del lóbulo inferior izquierdo. No se observa derrame pleural. Corazón de tamaño normal. Lipoma intramuscular en el músculo redondo menor izquierdo.
Impresión diagnóstica: Adenopatías mediastinicas en las localizaciones mencionadas. Lipoma del músculo redondo menor izquierdo.